Informe de TC de tórax

Hallazgos:
Árbol traqueo-bronquial principal permeable. No se observa imágenes de condensación ni nódulos sospechosos. Mínimo enfisema centrolobulillar. Superficies pleurales y pericardio sin alteraciones. Corazón de tamaño normal. Calcificación de las paredes aórticas y coronarias, con compromiso de la raíz aórtica, del arco y de la aorta descendente, sin placas significativas en la aorta ascendente. Grandes vasos mediastínicos de calibre normal. No se observa linfonodos mediastínicos de tamaño mayor de 10 mm. Esqueleto torácico sin lesiones infiltrativas. Fracturas antiguas del arco anterior de la 4ta a 7ma costillas izquierdas. Imágenes hiperdensas en el seno renal derecho, posiblemente excreción de medio de contraste de examen previo.

Impresión diagnóstica:
Ateroesclerosis aórtica y coronaria. Mínimo enfisema pulmonar.